DESCRIPCIÓN DE HALLAZGOS:
Árbol traqueo-bronquial principal permeable. Pulmones adecuadamente insuflados, sin imágenes de condensación ni nódulos sospechosos mayores a 5 mm. Opacidades reticulares bilaterales subpleurales de predominio basales, sin cambios. Leve enfisema paraseptal en ambos lóbulos superiores sin variación. Superficies pleurales y pericardio sin alteraciones. Cardiomegalia con dilatación de la aurícula izquierda e hipertrofia ventricular ipsilateral. Marcapasos bicameral en hemitórax superior izquierdo con extremos distales en aurícula y ventrículo derecho. Grandes vasos mediastínicos de trayecto y calibre normales. Leve ateromatosis parcialmente calcificada de la aorta sin cambios. Linfonodo subaórtico de leve mayor tamaño que en estudio anterior, sin embargo de similar morfología y estructura, mide 13 mm. El resto de la linfonodos mediastínicos no presenta cambios. Espondilosis dorsal. Esqueleto torácico sin lesiones traumáticas ni de aspecto agresivo.

IMPRESIÓN:
Linfonodo subaórtico de leve mayor tamaño que en el estudio anterior. Enfermedad pulmonar intesticial sin variación significativa. Leve enfisema paraseptal bilateral. Resto del estudio sin cambios.